Hallazgos: Tráquea y bronquios principales permeables. Finas imágenes reticulares asociadas a bronquiolectasias por tracción de distribución preferentemente periférica sin un gradiente ápico-basal significativo, sin evidencias de panalización, siendo mayor compromiso en segmento anterior del lóbulo superior izquierdo y la língula, sin cambios con examen previo. Superficies pleurales y pericárdicas sin alteraciones. No hay derrame pleural. Grandes vasos mediastínicos son de calibre y trayecto normal. Aorta ascendente mide 25 mm, descendente mide 21 mm y tronco de la arteria pulmonar 28 mm. Algunas calcificaciones parietales aorticas. Corazón de tamaño normal. Ganglios calcificados paratraqueales inferiores sin cambios, el resto de los linfonodos mediastínicos son menores a 10 mm.
Impresión diagnóstica: Enfermedad pulmonar difusa fibrosante con patrón posible UIP.